Informe de TC de tórax

Descripción de hallazgos:
Examen técnicamente adecuado, con buena opacificación de la arteria pulmonar y sus ramas. No se observan defectos de llene en el árbol arterial pulmonar compatibles con trombos. Tronco de la arteria pulmonar de 30 mm de diámetro, con una relación Ap/Ao mayor a 1. Ducto arterioso persistente. Cámaras cardiacas de tamaño conservado, con relación VD/VI < 1. Aumento de grosor en la pared libre del VD de aproximadamente 6 mm. Reflujo de contraste hacia la vena cava inferior y venas hepáticas. No se observan linfonodos mediastínicos aumentados de tamaño. Superficies pleurales y pericardio sin alteraciones. Árbol traqueo-bronquial principal permeable. Pulmones sin imágenes de condensación ni nódulos sospechosos. patrón en mosaico bilateral del muslo con disminución de calibre de los vasos pulmonares en los segmentos hipodensos. Finas bandas atelectásicas lineales bilaterales. Esqueleto torácico sin lesiones. Hernia de la linea media supraumbilical con contenido adiposo sin signos de complicación.

Impresión:
Examen sin evidencias de tromboembolismo pulmonar. Signos de hipertensión pulmonar, con ducto arterioso persistente. Patrón en mosaico sugerente de hipertensión pulmonar, menos probable por patología bronquial obstructiva. Finas bandas atelectásicas lineales bilaterales. Hernia de la linea media sin signos de complicación.